Tomografía computada de tórax
Hallazgos: Árbol traqueo-bronquial principal permeable. No se observa focos de condensación ni nódulos sospechosos. Granuloma calcificado de 2 mm en el segmento anterior de lóbulo superior derecho. Área focal de opacidad en vidrio esmerilado en la periferia del segmento lingular hacía anterior, mal delimitada, sugerente de neumonitis post radioterapia. Superficies pleurales y pericárdica sin alteraciones. Corazón de tamaño normal. Grandes vasos mediastínico de trayecto y calibre conservado. No se observan linfonodos mediastínicos mayores de 10 mm. En el esqueleto torácico no se observan lesiones traumáticas ni destructivas. Reservorio de quimioterapia en la región pectoral derecha con extremo distal de catéter en vena cava superior.
Impresión diagnóstica: Sin evidencia de diseminación torácica. Foco inflamatorio en lóbulo superior izquierdo posiblemente post radioterapia.